Tomografía computada de tórax
Descripción de hallazgos: Se obtiene contraste adecuado de la arteria pulmonar y sus ramas. El tronco de la arteria pulmonar se observa de calibre normal. No se observa defectos de llene sugerentes de trombo hasta ramas segmentarias. Foco de atenuación en vidrio esmerilado en el segmento anterior del lóbulo superior izquierdo. Focos de condensación en ambos lóbulos inferiores. Pequeño derrame pleural a derecha laminar. Cámaras cardíacas de tamaño normal. Arbol tráqueo bronquial principal permeable.
Impresión: Examen negativo para tromboembolismo pulmonar. Foco de condensación compatible con neumonía.